Hallazgos: Árbol tráqueo-bronquial principal permeable. Patrón reticular intralobulillar asociado a bronquiolectasias bilaterales con gradiente apico basal. No se observa panalización. Escasas áreas de vidrio esmerilado parcheadas bilaterales. Grandes vasos mediastínicos de trayecto normal. El tronco de arteria pulmonar mide 34 mm. Placas de ateroma calcificado aórtico. No se observa derrame pleural. No se observa linfonodos mediastínicos aumentados de tamaño. Corazón de tamaño normal. Esqueleto óseo sin evidencia de lesiones destructivas ni infiltrativas. Nódulo tiroideo calcificado izquierdo de 5 mm.
Impresión: Enfermedad pulmonar difusa fibrosante, con patrón de posible UIP. Ateromatosis aórtica. Nódulo tiroideo izquierdo.